TC de tórax

Hallazgos:
Árbol traqueo bronquial principal permeable. Pequeños divertículos traqueales postero laterales derechos. Tenue enfisema centrolobulillar apical bilateral. No se observan imágenes de condensación ni nódulos. Superficies pleurales y pericardio sin alteraciones. Grandes vasos mediastínicos de calibre y trayecto normales. Ateromatosis aórtica. No se observan linfonodos mediastínicos aumentados de tamaño.

Impresión:
Leve enfisema pulmonar. Ateromatosis aórtica.